TC de tórax
Hallazgos: Tráquea y vía aérea central permeables. Pulmones parcialmente insuflados, con engrosamiento septal difuso bilateral, asociado a engrosamiento peri bronquial, elementos sugerentes de edema. También hay escasas opacidades reticulares inespecíficas en la periferia de ambos campos. No observo panalización. No hay focos de consolidación. Corazón aumentado de tamaño. Marcapaso con extremo de electrodos en cavidades derechas. Calcificaciones pericárdicas o miocárdicas en relación a pared lateral del ventrículo izquierdo.
Impresión: Cambios compatibles con edema pulmonar intersticial. Gran cardiomegalia, ateromatosis aorto coronaria. Mínimo derrame pleural. No se demostró un foco neumónico en este estudio.